TC DE TÓRAX
HALLAZGOS: Vía aérea principal permeable. No se identifica imágenes de condensación ni nódulos pulmonares sospechosos. Superficies pleurales y pericardio sin alteraciones. Corazón de tamaño normal. Grandes vasos mediastínicos de calibre conservados. Escasas placas marginales aórticas parcialmente calcificadas. Leve dilatación de arterias bronquiales. No se observan linfonodos mediastínicos aumentado de tamaño. Esqueleto torácico sin lesiones de aspecto agresivo. línea pequeña hernia hiatal por deslizamiento.
IMPRESIÓN: Sin signos de diseminación torácica. Hernia hiatal.